TC de tórax

Descripción de hallazgos:
Árbol traqueo bronquial principal permeable. Artefacto por movimiento respiratorio, mayor hacia los lóbulos inferiores. Focos pequeños de relleno alveolar y vidrio esmerilado periférico en el lóbulo superior izquierdo. Pequeñas opacidades nodulares en árbol en brote con aspecto de bronquiolitis en ambos campos. Atelectasias bibasales. No se observa derrame pleural. No se observa derrame pericárdico. Corazón de tamaño normal. Ateromatosis cálcica coronaria. Grandes vasos mediastínicos de trayecto y calibre normales. Mínimas placas calcificadas en la raíz aórtica y aorta descendente. Catéter venoso yugular y derecho con extremo distal en vena cava superior. No se observa linfonodos mediastínicos aumentados de tamaño. Linfonodos calcificados mediastínicos e hiliares izquierdos. Fracturas antiguas costales bilaterales. Sonda enteral avanzada a estómago.

Impresión:
Foco de relleno alveolar en el lóbulo superior izquierdo, y pequeño foco de bronquiolitis bilaterales que puede ser de origen inflamatorio - Infeccioso. Ateromatosis aortocoronaria. Fracturas antiguas costales bilaterales.